Hallazgos:
Escoliosis de la columna dorsal severa, de convexidad derecha, que determina deformidad importante de la caja torácica. La tráquea y los dos bronquios principales se ven permeables, hay ocupación completa del lumen del bronquio lobar inferior derecho, por material hipodenso, con pequeñas burbujas en su interior y que parece corresponder a secreciones. Opacidad con broncograma aéreo esbozado del lóbulo inferior derecho, que en este estudio no contrastado presenta una densidad heterogénea, con estructuras hipodensas saculares bifurcadas que parecen corresponder a bronquiectasias quísticas llenas de secreción mucosa. En el resto del parénquima pulmonar no se observa bronquiectasias. No se demuestra masas mediastínicas. Opacidad tenue en vidrio esmerilado comprometiendo el segmento superior del lóbulo inferior izquierdo. No observo derrame pleural.

Impresión diagnóstica:
Ocupación del bronquio lobar inferior derecho, lóbulo inferior derecho completamente opacificado, con imágenes sugerentes de bronquiectasias quísticas llenas de secreción. Escoliosis severa, con deformidad secundaria de la caja torácica.